TC DE TÓRAX
HALLAZGOS: Reservorio de quimioterapia en región pectoral izquierda, con extremo distal en vena cava superior. Árbol traqueo-bronquial principal permeable. No se observan focos de condensación Nódulo de 3 mm, en segmento apical del lóbulo superior derecho, sin cambios. No se observan nuevos nódulos. Superficies pleurales y pericardio sin alteraciones. Corazón de tamaño normal. Grandes vasos mediastínicos de trayecto y calibre normal. No se observan linfonodos hiliares ni mediastínicos mayores de 10 mm. Bocio leve Esqueleto torácico con cambios degenerativos. Sin evidencia de lesiones infiltrativas ni destructivas.
IMPRESIÓN DIAGNÓSTICA: Pequeño nódulo pulmonar estable en tamaño.